Informe de TC de tórax

Descripción de hallazgos:
Se logra adecuado contraste a nivel de arteria pulmonar y ramas segmentarias. No se observan defectos de llene sugerentes de trombos. Arteria pulmonar a nivel de la bifurcación de calibre normal. Cámaras cardiacas de tamaño normal, sin desviación de septo y con relación VD/VI menor a 1. Árbol tráqueo-bronquial principal permeable. Grandes vasos mediastínicos de trayecto y calibre normal. Pulmones bien insuflados con tenue patrón de atenuación en mosaico. Algunas opacidades de base pleural la mayor en LSI. No se observa derrame pleural. No se observa linfonodos mediastínicos aumentados de tamaño. Suturas de esternotomía continuas.

Impresión:
Examen negativo para tromboembolismo pulmonar.